Informe de TC de tórax
Descripción de hallazgos: Árbol traqueobronquial principal permeable. No se observan focos de condensación. Nódulo sólido de 3 mm en el segmento posterior de lóbulo superior derecho (imagen 78). Otros dos nódulos con opacidad en vidrio esmerilado en el segmento basal posterior del lóbulo inferior derecho de 4 mm (imagen 256 y 263). Nódulo calcificado en el segmento superior del lóbulo inferior izquierdo de 3 mm, benigno. Bandas atelectásicas basales posteriores. No se observa derrame pleural. Corazón de tamaño normal. Pericardio sin alteraciones. Grandes vasos mediastínicos de trayecto y calibre conservados. Ateromatosis coronaria y calcificación del plano válvular mitral. Algunas placas de ateroma calcificadas en la aorta. Arteria vertebral izquierda nace del arco aórtico, de aspecto hipoplásico. No se observan adenopatías mediastínicas ni axilares. Cambios degenerativos de la columna dorsal. Esqueleto torácico sin lesiones óseas destructivas. Dilatación esofágica, con cambios postquirúrgicos en su tercio distal.
Impresión: Nódulos pulmonares derechos sólidos y en vidrio esmerilado de carácter indeterminado. Ateromatosis aórtica y coronaria.